TC DE TÓRAX
HALLAZGOS: Examen técnicamente adecuado, con buena opacificación de la arteria pulmonar y sus ramas. No se observan defectos de llene en el árbol arterial pulmonar compatibles con trombos. Tronco de la arteria pulmonar de 30 mm de diámetro. Cámaras cardiacas de tamaño conservado, con relación VD/VI < 1. No se observa derrame pericárdico. Restantes grandes vasos mediastínicos de trayecto y calibre habitual. No se observan linfonodos mediastínicos aumentados de tamaño. Superficies pleurales sin alteraciones. Árbol traqueo-bronquial principal permeable. Múltiples focos de condensación de distribución predominantemente periférica y con compromiso de todos los lóbulos pulmonares. Uno de ellos con signo del atolón en el segmento superior del LID. Opacidades lineales en banda en los aspectos posteriores de los segmentos basales de ambos lóbulos inferiores. Esqueleto torácico sin lesiones de aspecto agresivo. Esteatosis hepática y pequeña hernia hiatal.
IMPRESIÓN: Examen sin evidencia de tromboembolismo pulmonar. Hallazgos altamente sugerentes de neumonía por COVID 19. Leve dilatación del tronco de la arteria pulmonar. Esteatosis hepática. Hernia hiatal.